TC de tórax

Descripción de hallazgos:
Se obtiene adecuada representación del tronco de la arteria pulmonar y sus ramas principales, segmentarias y subsegmentarias, sin imágenes de trombos. El tronco de la arteria pulmonar mide 27mm. Aorta torácica y troncos supraoórticos de calibre normal, permeables. Corazón de tamaño normal, con leve derrame pericárdico. Árbol tráqueo-bronquial principal permeable. Bandas atelectásicas en ambos lóbulos inferiores. No se observa imágenes de condensación. No se observa derrame pleural. No se observa linfonodos mediastínicos aumentados de tamaño. Adenopatías axilares bilaterales, la de mayor tamaño a izquierda mide 18 mm.

Impresión:
Examen negativo para TEP. Leve derrame pericárdico. Bandas atelectásicas en ambos lóbulos inferiores. Adenopatías axilares